Antecedentes clínicos: Neoplasia pulmonar operada. Control.
Descripción de hallazgos: Tráquea y bronquios permeables. Suturas pulmonares y cambios quirúrgicos a la altura de la cisura mayor que estaban presentes previamente y no presentan variaciones. No se observan focos de condensación. Superficies pleurales normales. Corazón y grandes vasos sin cambios. Leve cantidad de líquido pericárdico. Linfonodos hiliares y mediastínicos de tamaño normal. Estructura ósea sin lesiones destructivas o infiltrativas.
Impresión: Examen sin hallazgos sugerentes de recidiva o diseminación en el tórax.